Tomografía computada de tórax
Hallazgos: Se compara con TAC previo del 6.09.2010. Se observan numerosos nódulos pulmonares, menores de 1 cm de diámetro y estables en tamaño. En el segmento basal lateral del lóbulo inferior derecho se observa un nódulo mayor de 1 cm (1,3 cm), estable en tamaño. No han aparecido nuevas lesiones pulmonares. La lesión costal ha disminuido de tamaño. Mide 7,1 x 2,6 cm y medía aproximadamente 8 x 4.1 cm. Ha desaparecido la atenuación en vidrio esmerilado visible en ambos pulmones en examen previo, que aparentemente correspondía a edema por síndrome nefrótico. Las adenopatías mediastínicas paratraqueales, precarinales, subcarinales e hiliares no han variado de tamaño.
Impresión: Control de Ca renal metastásico. Se aprecia estabilidad del tamaño de los nódulos pulmonares y de las adenopatías mediastínicas. Disminución de tamaño de la lesión metastásica costal.